DESCRIPCIÓN DE HALLAZGOS:
Tráquea y bronquios permeables y de calibre normal. Moderado derrame pleural bilateral asociado a condensación atelectásica de los lóbulos inferiores, esto último mayor a derecha. Leve condensación subpleural en el lóbulo superior derecho En el resto del parénquima pulmonar no se observan focos de condensación ni nódulos. Aorta de calibre normal. En el territorio vascular pulmonar destacan defectos de llene en arterias para el lóbulo superior derecho, lóbulo superior izquierdo y lóbulo inferior izquierdo compatible con tromboembolismo. Hay un trombo que cabalga en la bifurcación de la arteria pulmonar. El tronco de la arteria pulmonar es de calibre normal. Aumento de tamaño de la aurícula y el ventrículo derecho con una relación ventrículo derecho-ventrículo izquierdo mayor de uno compatible con sobrecarga ventricular.

IMPRESIÓN:
Hallazgos compatibles con tromboembolismo pulmonar bilateral con signos de sobrecarga ventricular derecha. Moderado derrame pleural bilateral asociado a condensación atelectásica en los lóbulos inferiores.